Informe de TC de tórax
Hallazgos: Árbol traqueo-bronquial principal permeable. Han aparecido múltiples focos parchados de vidrio esmerilado subpleurales con compromiso en todos los lóbulos pulmonares de predominio en lóbulos inferiores , asociado a algunas bandas subpleurales, no observo condensación ni retracción. Trazas de enfisema pulmonar. Superficies pleurales y pericardio sin alteraciones. Corazón de tamaño normal. Calcificaciones en arteria coronaria descendente anterior. Grandes vasos mediastínicos de calibre conservado. El tronco de la pulmonar mide 26mm. Leve disminución de tamaño del timo y de adenopatías axilares y cervicales. Lesión focal lítica con bordes escleróticos en aspecto anterior de cuerpo vertebral de T1 de similares características a estudio previo. Espondilosis dorsal.
Impresión: Neumonía multifocal en patrón reportado como típico de COVID-19. Reducción leve del tamaño del timo y adenopatías axilares y cervicales. Ateromatosis coronaria. Lesión focal en cuerpo de T1 de aspecto indeterminado ya descrita en estudio previo.